Informe de TC de tórax
Descripción de hallazgos: Examen técnicamente adecuado, con buena opacificación de la arteria pulmonar y sus ramas. Pequeño modo de efecto de llene en arteria segmentaria para segmento basal lateral izquierdo. Se aprecia otro defecto de llene en arteria para segmento superior de la língula. Tronco de la arteria pulmonar de 22 mm de diámetro. Cámaras cardiacas de tamaño conservado, con relación VD/VI < 1. Grandes vasos mediastínicos sin alteraciones. No se observan linfonodos mediastínicos aumentados de tamaño. Superficies pleurales y pericardio sin alteraciones. Árbol traquebronquial principal permeable. Parénquima pulmonar sin imágenes de condensación. Atelectasias subsegmentarias basales izquierdas y en lóbulo medio derecho. Nódulo sólido de 8 mm en el segmento superior de la língula Tres nodulos menores de 6 mm en segmento superior del lobulo inferior derecho. Nodulo pulmonar de 4 mm en segmento lateral del lobulo medio. Esqueleto torácico sin lesiones. Múltiples lesiones hepáticas y esplénicas hipodensas.
Impresión: Tromboembolismo pulmonar de aspecto crónico en arterias para segmento basal lateral y el segmento superior de la língula, sin signos de sobrecarga de VD. Atelectasias subsegmentarias. Peque;os nodulos pulmonares de naturaleza indeterminada. Se sugiere control.